Informe de TC de tórax

Hallazgos:
Árbol traqueo bronquial principal permeable. No se observa imágenes de condensación ni nódulos pulmonares. Cambios de aspecto postquirúrgico del lóbulo medio y lóbulo inferior derecho. Pequeña hernia pulmonar del lóbulo medio. No se observa derrame pleural. Grandes vasos mediastínicos permeables. El tronco de arteria pulmonar mide 21 mm de diámetro. Reservorio de quimioterapia pectoral derecho con extremo distal de catéter en ventrículo derecho. Corazón de tamaño normal. No se observa derrame pericárdico. Linfonodos hiliares y mediastínicos de tamaño normal. No se observa lesiones óseas infiltrativas. Lesión ósea en borde lateral derecho del cuerpo vertebral de T1, de márgenes escleróticos, sin cambios respecto a estudio previo.

Impresión:
Sin evidencia de diseminación torácica.